Tomografía computada de tórax

Hallazgos:
Árbol traqueobronquial principal permeable. No se observan imágenes condensación. Persiste opacidad nodular en vidrio esmerilado de 5 mm en segmento apical del lóbulo superior derecho, sin cambios (imagen 105). No se observan otros nódulos sospechosos. Adherencia pleuropulmonar en el segmento apical del lóbulo superior derecho persiste sin cambios. Superficie pleurales y pericardio sin alteraciones. Corazón de tamaño normal. Grandes vasos mediastínicos de calibre y trayecto normales. Placas ateromatosas calcificadas en vasos coronarios, aorta y vasos supraaórticos. No se observan linfonodos mediastínicos ni hiliares aumentadas tamaño. Reservorio de quimioterapia en plano subcutáneo de la región pectoral derecha, con extremo distal del catéter en vena cava superior. No se observan lesiones óseas traumáticas ni destructivas.

Impresión:
Nódulo pulmonar derecho, sin cambios. Ateromatosis cálcica aortocoronaria.